Tomografía computada de tórax
Hallazgos: Árbol traqueo-bronquial principal permeable. Leve engrosamiento bronquial difuso. No se observan imágenes de condensación ni nódulos pulmonares mayores de 5 mm. Pequeños nódulos poligonales menores de 5 mm en los segmentos ápicoposterior del LSI y superior del LII (imágenes 89 y 120 respectivamente), en LSD (imágenes 116 y 124) y en LID (imagen 222), que pueden corresponder a linfonodos intrapulmonares. Banda atelectásica subsegmentaria del segmento inferior de la língula. Superficies pleurales y pericardio sin alteraciones. Grandes vasos mediastínicos de calibre y trayecto normales. Corazón de tamaño normal. No se observan linfonodos mediastínicos aumentados de tamaño. Cambios degenerativos en la dorsal. Imagen bien definida en cuerpo vertebral de T10, de aspecto no agresivo, que puede corresponder a un hemangioma.
Impresión: Examen sin hallazgos patológicos significativos.